TC de tórax

Descripción de hallazgos:
No se observan defectos de llene endovasculares en el árbol arterial pulmonar. Tronco de la arteria pulmonar de 27 mm de diámetro. Relación VD/VI < 1. Ambos valores en rango normal. Aorta torácica con placas de ateroma. Linfonodos mediastínicos de tamaño normal. Corazón aumentado de tamaño a expensas de las cavidades izquierdas. Superficies pleurales y pericardio sin alteraciones. Árbol traqueo-bronquial principal permeable. Pulmones adecuadamente insuflados, sin imágenes de condensación ni nódulos evidentes. Enfisema pulmonar centroacinar de predominio en lóbulos superiores. Opacidades de aspecto atelectásico posterior bilateral. Esqueleto torácico sin lesiones.

Impresión:
Examen sin evidencias de TEP. Enfisema pulmonar. Cardiomegalia.